HALLAZGOS: Adecuado contraste de la arteria pulmonar y sus ramas. No se observa defectos de llene compatibles con trombos. Dilatación de la arteria pulmonar, mide 34 mm. Corazón aumentado de tamaño, con mayor crecimiento de las aurículas. No se observa derrame pericárdico. Calcificaciones en arterias coronarias. Aorta torácica de calibre conservado, con placas de ateroma parcialmente calcificadas parietales, así como en el origen de los troncos supraaórticos. No se observa adenopatías. Derrame pleural bilateral moderado, con densidad de liquido. Marcapasos en hemitórax anterior izquierdo, con extremos de electrodos en aurícula y ventrículo derechos. Vía aérea principal permeable. No se observa condensaciones ni nódulos sospechosos. Atelectasias parciales de los lóbulos inferiores. Leve engrosamiento septal liso y del intersticio axial pulmonar bilateral. Catéter yugular derecho con extremo distal en vena cava superior. Secuelas de fracturas costales anteriores bilaterales y en el cuerpo del esternón. Tiroides aumentada de tamaño, con nódulos y calcificaciones bilaterales. Nódulos hepáticos múltiples de aspecto quístico. Quistes parapiélicos en riñón derecho y pequeñas calcificaciones en el seno renal derecho, sin hidronefrosis. Leve cantidad de líquido libre peritoneal perihepática y periesplénico.
IMPRESIÓN: Sin evidencias de tromboembolismo pulmonar. Dilatación de arteria pulmonar, sugerente de hipertensión pulmonar. Cardiomegalia. Moderado derrame pleural bilateral y leve ascitis. Algunos signos de edema pulmonar. Bocio nodular. Ateromatosis aortocoronaria.